Tomografía computada de tórax
Hallazgos: Árbol traqueo-bronquial principal permeable. Nódulo sólido de 5 mm en el segmento anterior del LSD, no presente en examen previo (imagen 71/246). Nódulo sólido de mayor tamaño, antes medía 3 mm, actualmente mide 5 mm, en el segmento basal anteromedial del LII (imagen 123). No se identifican focos de condensación ni neumotórax. Superficies pleurales y pericardio sin alteraciones. Grandes vasos mediastínicos de trayecto y calibre normales. Aterosclerosis aórtica. Corazón de tamaño normal. No se observa linfonodos mediastínicos aumentados de tamaño. Esqueleto torácico sin lesiones traumáticas ni infiltrativas evidentes. Catéter central derecho con extremo distal en aurícula derecha.
Impresión diagnóstica: Nódulos pulmonares, en el lóbulo superior derecho no presente en examen previo y en lóbulo inferior izquierdo de mayor tamaño. Aterosclerosis aórtica.